Tomografía computada de tórax

Descripción de hallazgos:
Árbol tráqueo-bronquial principal permeable. Grandes vasos mediastínicos de trayecto y calibre normal. Impactación mucosa de bronquios distales en lóbulo superior derecho, língula y bibasales, asociado a dilatación bronquial y nodulos centrolobulillares. Opacidad en vidrio esmerilado en segmento anterior del LSD. No se observa derrame pleural. Adenopatias paratraqueales bilaterales y subcarinales. Corazón de tamaño normal.

Impresión:
Los hallazgos descritos son compatibles con bronquiolitis infecciosa. Adenopatías mediastínicas.